Tomografía computada de tórax

Hallazgos:
Leve neumotorax a derecha, en su mayoría localizado en la región apical, adyacente a una bula subpleural de 2 cm que presenta discontinuidad de su pared. Enfisema paraseptal bilateral en lóbulos superiores, asociado a algunas bulas, mayor a derecha. Árbol tráqueo-bronquial principal permeable. Condensación bibasal, mayor a derecha. No se observa derrame pleural. Tubo de drenaje pleural, con extremo distal adosado al mediastino. Grandes vasos mediastínicos de trayecto y calibre normal. Tronco de arteria pulmonar 24 mm. Corazón de tamaño normal. No se observa linfonodos mediastínicos aumentados de tamaño. Fracturas consolidadas del aspecto posterolateral de la séptima y octava costillas derechas, sin desplazamiento de fragmentos.

Impresión diagnóstica:
Neumotorax leve derecho, adyacente a una bula apical subpleural rota. Enfisema leve y bulas biapicales. Condensación bibasal.